DESCRIPCIÓN DE HALLAZGOS:
Examen técnicamente adecuado, con buena opacificación de la arteria pulmonar y sus ramas. No se observan defectos de llene en el árbol arterial pulmonar compatibles con trombos. Tronco de la arteria pulmonar de 23 mm de diámetro. Cardiomegalia, con relación VD/VI < 1. Grandes vasos mediastínicos sin alteraciones. Placas parietales calcificadas en aorta. No se observan linfonodos mediastínicos aumentados de tamaño. Superficies pleurales y pericardio sin alteraciones. Árbol traqueo-bronquial principal permeable. Pulmones hipoinsuflados. Engrosamiento intersticial difuso y algunas áreas de opacidad en vidrio esmerilado asociado a derame pleural bilateral leve-moderado, con atelectasias pasivas subsegmentarias basales, hallazgos que pueden traducir signos de congestión pulmonar. No se observan imágenes de condensación ni nódulos mayores de 4mm. Esqueleto torácico sin lesiones traumáticas actuales ni infiltrativas evidentes. Suturas metálicas de esternotomía en línea media, continuas. Clips quirúrgicos sobreproyectados al mediastino.

IMPRESIÓN:
Examen sin evidencias de tromboembolismo pulmonar. Signos de congestión pulmonar y derrame pleural bilateral leve-moderado. Cardiomegalia. Ateromatosis aórtica.